TC DE TÓRAX

HALLAZGOS:
Tráquea y bronquios principales permeables. Cambios post quirúrgicos en el lóbulo superior izquierdo en relación con nódulo pulmonar resecado. En el resto del parénquima se observa al menos un pequeño nódulo en el lóbulo superior derecho, de aspecto benigno que impresiona estar del arbol bronquial. En el pulmón izquierdo se observan 5 nódulos y un pequeño granuloma calcificado. Dos de estos nódulos se ubican en el lóbulo superior izquierdo, uno de los cuales era visible en examen anterior y mide 3 mm. El otro nódulo mide 4 mm. En el lóbulo inferior izquierdo se observan tres nódulos, no mayores de 4 mm, uno de los cuales era visible en examen anterior y no presenta variaciones. No se visualizan focos de condensación. Escasos quistes subpleurales en lóbulos inferiores, el mayor de ellos de 2.3 cm, ubicado en el lóbulo inferior izquierdo. En el mediastino los grandes vasos presentan configuración y calibre normal. Ateromatosis aórtica. Corazón de tamaño conservado. No se observan linfonodos hiliares o mediastínicos aumentados de tamaño. Catéter de quimioterapia con extremo en vena cava superior.

IMPRESIÓN:
Nódulo pulmonar izquierdo resecado. Pequeños nódulos pulmonares bilaterales, menores de 4 mm, algunos de los cuales estaban presentes en examen previo y no presentan variación. Se sugiere controlar. Nódulo pulmonar izquierdo resecado, sin signos de recidiva. Ateromatosis aórtica.